TC DE TÓRAX

HALLAZGOS:
Árbol traqueo bronquial principal permeable. El nódulo del lóbulo medio mide actualmente 5 mm de diámetro y ha desaparecido la imagen de cavitación central (imagen 155). Las dos opacidades nodulares mal definidas del segmento basal lateral del lóbulo inferior derecho de 6 y 9 mm de diámetro no presentan cambios (imagen 226). Nódulo de 8 mm de diámetro en el segmento superior del lóbulo inferior izquierdo, ha desaparecido la imagen de cavitación central que presentaba en examen previo (imagen 122). La opacidad nodular periférica en el segmento basal lateral del lóbulo inferior izquierdo de 8 mm ha disminuido a 5 mm de diámetro (imagen 224). Ha aparecido una banda atelectásica en el segmento basal posterior del lóbulo inferior izquierdo. No se observa derrame pleural. Grandes vasos mediastínicos de trayecto y calibre normales. Catéter de quimioterapia con su extremo distal en vena cava superior. No se observa linfonodos mediastínicos aumentados de tamaño.

IMPRESIÓN DIAGNÓSTICA:
Control de nódulos pulmonares, algunos estables y otros con disminución de su tamaño y/o desaparición de las imágenes de cavitación. Banda atelectásica en el lóbulo izquierdo.